Descripción de hallazgos: Árbol traqueobronquial principal permeable. Banda atelectásica en LM. Parénquima pulmonar sin imágenes de condensación ni nódulos sospechosos. Algunos nódulos pequeños calcificados de aspecto benigno. Opacidades subpleurales atelectásicas. Superficies pleurales y pericardio sin alteraciones. Corazón de tamaño normal. Grandes vasos mediastínicos de trayecto y calibre normales. Algunas calcificaciones parietales en arco aórtico y aorta descendente. Masa axilar derecha de hasta 41 mm de posible origen adenopático. Presenta áreas hipodensas y bordes redondeados bien definidos. Adenopatías axilares adyacentes de hasta 12 mm. Calcificaciones en el parénquima mamario bilaterales. Nódulo mamario izquierdo de 6 mm en la unión de ambos cuadrantes inferiores. No se observa linfonodos mediastínicos mayores a 10 mm. No se aprecia lesiones óseas traumáticas ni destructivas.
Impresión diagnóstica: Masa axilar derecha de probable origen adenopático. Adenopatías axilares derechas.